TC de tórax

Descripción de hallazgos:
Árbol tráqueo-bronquial principal permeable. Pulmones sin imágenes de condensación ni nódulos sospechosos. No se observa derrame pleural. Grandes vasos mediastínicos de trayecto y calibre normal. Corazón de tamaño normal. Leve cantidad de líquido pericárdico. No se observa linfonodos mediastínicos mayores de 10 mm. Imagen focal esclerótica de 6 mm, en el primer arco costal derecho. Imagen focal lítica de bordes escleróticos, bien definidos, sin reacción perióstica, que mide 10 mm, ubicada en el 8vo arco costal posterior derecho. Imagen nodular hipodensa en el lóbulo derecho de la tiroides, que mide 29 mm. Calcificación de 2 mm en el seno renal derecho, que puede corresponder a pequeño cálculo no obstructivo.

Impresión diagnóstica:
Imagen focal lítica del 8vo arco costal derecho, de aspecto no agresivo. Imagen focal esclerótica del 1er arco costal derecho. Nódulo tiroideo derecho.